TC de tórax
Descripción de hallazgos: Árbol traqueo-bronquial principal permeable. Secreciones en el lumen de la tráquea y bronquios principales. Nódulo pulmonar sólido de 18 mm en el segmento superior del lóbulo inferior derecho, que ha aumentado levemente de tamaño respecto a examen previo (medía 14 mm) y otro de 10 mm en el segmento apicoposterior del lóbulo superior izquierdo, presenta leve aumento de tamaño con respecto a examen anterior (8 mm) y una pequeña cavitación. Enfisema paraseptal sustancial y centrolobulillar leve. Opacidades en bandas atelectásicas bibasales. Superficies pleurales y pericardio normales. Grandes vasos mediastínicos de tamaño y trayecto normales. Corazón de tamaño normal. Linfonodos mediastínicos menores de 10 mm de diámetro. Leve espondilosis dorsal, resto del esqueleto torácico sin lesiones. Reservorio de quimioterapia subcutáneo pectoral derecho, con extremo de catéter en vena cava superior.
Impresión diagnóstica: Los nódulos pulmonares han presentado leve crecimiento respecto a estudio previo. Enfisema pulmonar.